TC de tórax
Hallazgos: Árbol traqueo bronquial principal permeable. Grandes vasos mediastínicos de trayecto y calibre normal. No se observan linfonodos mediastínicos aumentados de tamaño. Pulmones bien insuflados, sin evidencias de condensación. Persiste nódulo del lóbulo medio de 6 mm de diámetro, sin cambios. Se observa otros pequeños nódulos pulmonares no mayores de 2 mm de diámetro que no presentan cambios con respecto a examen previo. Corazón de tamaño normal.
Impresión diagnóstica: Control nódulo pulmonar de lóbulo medio, sin cambios con respecto a examen previo.